Tomografía computada de tórax
Hallazgos: Árbol traqueo-bronquial principal permeable. Pulmones adecuadamente insuflados, sin imágenes de condensación. Nódulo sólido de 3 mm en el LM (im 77). Superficies pleurales y pericardio sin alteraciones. Corazón de tamaño normal. Calcificaciones coronarias. Aorta de calibre normal. Tronco de la arteria pulmonar de 33 mm. No se observa adenopatías mediastínicas ni hiliares. Linfonodos retrocrurales de hasta 6 mm, inespecíficos. Esqueleto torácico sin lesiones traumáticas ni infiltrativas evidentes. Engrosamiento parietal distal del esófago torácico, con extensión infradiafragmática, de aspecto neoplásico.
Impresión diagnóstica: Pequeño nódulo pulmonar derecho, inespecífico. Leve dilatación de la arteria pulmonar. Engrosamiento parietal distal del esófago torácico y unión gastroesofágica, de aspecto neoplásico.